INFORME DE TC DE TÓRAX
HALLAZGOS: Árbol tráqueo-bronquial principal permeable. Leve engrosamiento de las paredes bronquiales bilateral. Pulmones sin imágenes de condensación. Algunos nódulos pulmonares bilaterales menores de 3 mm. Enfisema pulmonar paraseptal bilateral leve. Tenues densidades micronodulares centrolobulillares periféricas en los lóbulos superiores, posiblemente en relación a hábito tabáquico. No se observa derrame pleural. Dilataciones saculares en la pared lateral de arco aórtico de 7 mm y en aorta descendente a nivel de la vena pulmonar inferior izquierda, de 10 mm. Placas de ateroma mixtas en aorta torácica y troncos supraaórticos. Corazón de tamaño normal. Ateromatosis cálcica en arterias coronarias. No se observa linfonodos mediastínicos aumentados de tamaño. Nódulo suprarrenal izquierdo de 22 mm de diámetro, de baja densidad (2 UH). Imagen focal hipodensa hepática de 9 mm adyacente a la vesícula, posiblemente quística.
IMPRESIÓN DIAGNÓSTICA: Enfisema pulmonar leve. Nódulos pulmonares bilaterales de naturaleza indeterminada. Dilataciones saculares de aorta torácica. Ateromatosis aórtica, de troncos supraaórticos y de arterias coronarias. Nódulo suprarrenal izquierdo, que puede corresponder a adenoma.